Hallazgos: Examen técnicamente adecuado, con buena opacificación de la arteria pulmonar y sus ramas. No se observan defectos de llene en el árbol arterial pulmonar compatibles con trombos. Tronco de la arteria pulmonar normal, mide 29 mm de diámetro. Grandes vasos mediastínicos sin alteraciones. Placas de ateroma calcificadas en aorta ascendente y descendente. No se observan linfonodos mediastínicos aumentados de tamaño. Condensación atelectásica del lóbulo inferior derecho. Moderado derrame pleural bilateral, mayor a derecha. Pericardio sin alteraciones. Corazón aumentado de tamaño. Árbol traqueo-bronquial principal permeable.
Impresión: Examen sin evidencias de tromboembolismo pulmonar. Derrame pleural bilateral leve, mayor a derecha Condensación atelectásica del lóbulo inferior derecho. Cardiomegalia. Ateroesclerosis de la aorta toracica.